TC DE TÓRAX

DESCRIPCIÓN DE HALLAZGOS:
Masa pulmonar de bordes irregulares, con realce heterogéneo que mide 84 x 55 mm, ubicada en segmento anterior del lóbulo superior izquierdo, que se extiende hacia la región hiliar izquierda e invade la pared del bronquio fuente ipsilateral hasta 13 mm de la carina. Se observa, además, invasión de los vasos pulmonares para dicho lóbulo y extensión de la masa hasta el tejido adiposo mediastinico anterior. Tráquea y bronquios fuentes permeables. No se observa condensaciones ni nódulos pulmonares mayores de 4 mm. Leve derrame pleural izquierdo. Corazón de tamaño normal. No se observa derrame pericárdico. Aorta de trayecto y calibre conservado. Tronco de la arteria pulmonar mide 24 mm. Ateromatosis de aorta descendente y arterias coronarias. Adenopatías mediastínicas paratraqueales superiores e inferiores bilaterales y subaórticas de hasta 15 mm. Adenopatías yugular inferior izquierda con centro hipodenso de aspecto necrótico que mide 20 mm. Adenopatías hiliares derechas de hasta 10 mm. Adenopatía en cadena mamaria interna izquierda de 10 mm. Lesión osteolítica fracturada del octavo arco costal posterior izquierdo. Imágenes escleróticas en cuerpos vertebrales y arcos costales. Reservorio de quimioterapia en región pectoral derecha con extremo distal en vena cava superior. Marcapaso en región pectoral izquierda con cables de electrodos continuos con extremos distales en aurícula y ventrículo derecho.

IMPRESIÓN DIAGNÓSTICA:
Masa pulmonar izquierda neoplásica con invasión hiliar, broncovascular y mediastínica. Adenopatías mediastínicas bilaterales, cervicales inferiores y mamarias internas a izquierda compatibles con diseminación secundaria. Leve derrame pleural izquierdo. Lesión osteolítica fractura costal izquierda compatible con implante secundario. Lesiones escleróticas del esqueleto torácico, que también pueden corresponder a diseminación secundaria. Ateromatosis aortocoronaria.